Hallazgos: Vía aérea principal permeable. Parénquima pulmonar de volumen y arquitectura normal, sin focos de condensación. Superficies pleurales y pericardio sin alteraciones. Corazón de tamaño normal. Grandes vasos mediastínicos de trayecto y calibre normales. No se observan linfonodos mediastínicos aumentados de tamaño. Esqueleto torácico sin lesiones.
Impresión: Sin hallazgos de significado patológico.